Descripción de hallazgos:
Se logra adecuado contraste a nivel de arteria pulmonar y ramas segmentarias. No se observan defectos de llenado sugerentes de trombos. Arteria pulmonar a nivel de la bifurcación de calibre normal, mide 19 mm. Cámaras cardiacas aumentadas difusamente de tamaño, sin desviación de septo y con relación VD/VI cercana a 1. Árbol tráqueo-bronquial principal permeable. Grandes vasos mediastínicos de trayecto y calibre normal. Ateromatosis calcica de aorta. Pulmones bien insuflados, sin imágenes de condensación ni nódulos. Atelectasia del segmento posterior del lobulo inferior. Derrame pleural bilateral. No se observa linfonodos mediastínicos aumentados de tamaño. Espondilosis dorsal.

Impresión:
Examen negativo para tromboembolismo pulmonar. Cardiomegalia. Derrame pleural bilateral.